Descripción de hallazgos:
Adecuada opacificación de arteria pulmonar y sus ramas. Arteria pulmonar de calibre normal con un diámetro de 2.6 cm. Se observa defecto de llene a nivel de la arteria pulmonar principal derecha, el que se extiende a la totalidad de sus ramas segmentarias. A izquierda se observa compromiso de la totalidad de las ramas segmentarias, sin comprometer la arteria pulmonar izquierda principal. La relación VD/VI es mayor a 1. Árbol traqueobronquial principal permeable. Derrame pleural bilateral, mayor a derecha asociada a fenómeno atelectásico pasivo ipsilateral. Dilatación aneurismática de la aorta ascendente. La región valvular mide 2,6 cm, la región sinusal 6.0 cm, la unión sinotubular 3.5 cm., posteriormente llega hasta 4.4 cm y la región previa a la emergencia del tronco innominado 3.5 cm. Leve cantidad de líquido pericardico.

Impresión:
Hallazgos compatibles con TEP bilateral, con signos de sobrecarga ventricular derecha. Aneurisma de Aorta ascendente, con mayor dilatación en la región sinusal. Derrame pleural bilateral, mayor a derecha.